TC DE TÓRAX

HALLAZGOS:
Tráquea y bronquios permeables. Secreciones bronquiales. Signos de hiperinsuflación pulmonar. Moderado enfisema pulmonar centrolobulillar. Engrosamiento bronquial bilateral que se extiende hacia la regiones basales y se asocia a leve reticulado subpleural periférico que son responsables de las opacidades lineales basales visibles en la radiografía. El compromiso mayor impresiona dado por el engrosamiento bronquial. No se observan signos de edema pulmonar en este control. Disminución de volumen del LID y atelectasia cicatricial en el segmento posterior, de morfología redondeada. Dos pequeños opacidades nodulares periféricas de 6 y 9 mm, de contorno bien delimitados. No se observa derrame pleural. Aterosclerosis aórtica y arteria coronaria. Aumento de calibre del tronco de la arteria pulmonar, mide 34 mm. Corazón aumentado de tamaño. Prótesis valvular mitral. Electrodos marcapasos con extremo en aurícula derecha. No se observa derrame pericárdico. Linfonodos mediastínicos levemente aumentados de tamaño. Enfisema de la partes blandas de la pared torácica en el lado izquierdo. Colelitiasis como hallazgo incidental.

IMPRESIÓN:
Enfisema pulmonar al menos moderado. Engrosamiento bronquial moderado de predominio basal bilateral y leve reticulado subpleural. Atelectasia parcial en el LID. Cardiomegalia. Prótesis valvular. Aterosclerosis aórtica y coronaria.